Hallazgos:
Leve engrosamiento bronquial difuso bilateral, mayor a derecha. Leve disminución de tamaño de las atelectasias parciales de los lóbulos inferiores. No se observa focos de condensación. Han aparecido pequeños nódulos centrolobulillares agrupados en el segmento posterior del lóbulo superior derecho, de aspecto inflamatorio. Líquido pleural laminar bilateral. Grandes vasos mediastínicos permeables. Signos de hipertensión pulmonar, ya descritos en exámenes anteriores. Imagen hipodensa lineal en la rama del segmento lateral del lóbulo medio, puede corresponder a artefacto por flujo o a trombo, en este estudio no angiográfico. Corazón con dilatación de las cámaras derechas, no se observa trombos intracavitarios ni derrame pericárdico. No han aparecido adenopatías. Resto del examen sin cambios significativos.